Hallazgos: El nódulo de 6 mm del segmento anterior del lóbulo superior no ha variado de tamaño. Linfonodos mediastínicos paratraqueales y aorto-pulmonares sin cambios de tamaño. El árbol tráqueo-bronquial principal se observa permeable. Las estructuras vasculares mediastínicas se observan de trayecto y calibre normal. Hay placas calcificadas en las paredes aórticas. Corazón de tamaño normal. No se observa derrame pericárdico.
Impresión diagnóstica: Nódulo pulmonar del lóbulo superior derecho con criterio de benignidad (no ha variado de tamaño en 5 años de seguimiento).